TOMOGRAFÍA COMPUTADA DE TÓRAX

HALLAZGOS:
Vía aérea principal permeable. No se observa focos de condensación ni nódulos mayores de 5 mm. Pequeñas calcificaciones puntiformes subpleurales en el segmento basal posterior del lóbulo inferior izquierdo, inespecíficas. No se observa derrame pleural. Pequeñas hernias diafragmáticas posteriores con contenido adiposo. Grandes vasos mediastínicos permeables y de calibre conservado. Escasas placas de ateroma parietales en aorta descendente. Corazón de tamaño conservado. No se observa derrame pericárdico. Linfonodos mediastínicos menores de 10 mm. Esqueleto torácico sin lesiones infiltrativas. Grandes osteofitos en la columna vertebral en la unión tóraco-lumbar, que comprimen el canal raquídeo. Pequeño nódulo hipodenso tiroideo izquierdo de 6 mm.

IMPRESIÓN:
Sin evidencias de diseminación secundaria. Mínima ateromatosis aórtica. Pequeño nódulo tiroideo izquierdo.